ANTECEDENTES: Cáncer de testículo.
HALLAZGOS: Vía aérea principal permeable. No se observa focos de condensación. Pequeño nódulo de 2 mm en el segmento apicoposterior de lóbulo superior izquierdo (imagen 89). Nódulo sólido de 5 mm en el segmento basal posterior del lóbulo inferior derecho (imagen 205). No se observa derrame pleural. Grandes vasos mediastínicos permeables y de calibre normal. Corazón de tamaño normal, no se observa derrame pericárdico. Linfonodos mediastínicos de tamaño normal. Esqueleto torácico sin lesiones destructivas.
IMPRESIÓN DIAGNÓSTICA: Pequeños nódulos pulmonares bilaterales de naturaleza indeterminada.